Informe de TC de tórax

Descripción de hallazgos:
Árbol traqueo-bronquial principal permeable. No se observa condensaciones pulmonares ni nódulos pulmonares sospechosos. Superficies pleurales y pericardio sin alteraciones. Corazón de tamaño normal. Grandes vasos mediastínicos de calibre y trayecto normales. No se observa linfonodos mediastínicos mayores de 10 mm. Espondilosis dorsal, resto del esqueleto torácico sin lesiones traumáticas ni destructivas. Catéter venoso central yugular derecho con reservorio de quimioterapia en zona pectoral derecha y extremo distal en aurícula derecha.

Impresión:
Examen sin hallazgos de diseminación.